TC DE TÓRAX

HALLAZGOS:
Vía aérea principal permeable, con algunas secreciones traqueales y en el bronquio fuente derecho. Atelectasia - condensación de gran parte del lóbulo inferior derecho. No se observa nódulos pulmonares de morfología sospechosa. Derrame pleural derecho leve y laminar izquierdo. Aumento difuso de tamaño la glándula tiroides. Grandes vasos mediastínicos de calibre normal, con extensas calcificaciones parietales aórticas. Corazón de tamaño normal. Calcificaciones coronarias. No se observa derrame pericárdico. Calcificación del anillo mitral y del plano valvular aórtico. Sin lesiones óseas agresivas. No se observaron adenopatías, algunos linfonodos calcificados hiliares derechos. Pequeña hernia hiatal por deslizamiento. Calcificaciones vasculares mamarias derechas. Algunos divertículos de las porciones valorables del colon, sin signos de complicación. Hernia de la línea media supraumbilical con contenido adiposo, sin signos de complicación.

IMPRESIÓN:
Condensación - Atelectasia del lóbulo inferior derecho. Derrame pleural derecho leve izquierdo laminar. Ateromatosis aortocoronaria. Bocio. Pequeña hernia hiatal.